Hallazgos: Vía aérea principal permeable. No se observa imagen de condensación. Atelectasias subsegmentarias en língula y lóbulos inferiores. Algunos nódulos pulmonares bilaterales menores de 4 mm. No se observa derrame pleural ni neumotórax. Grandes vasos mediastínicos de trayecto y calibre normales, con algunas placas de ateroma parcialmente calcificadas parietales aórticas y en troncos supraaórticos. Corazón de tamaño normal. Linfonodos mediastínicos e hiliares de tamaño normal.
Impresión: Pequeños nódulos pulmonares bilaterales de naturaleza indeterminada.